Informe de TC de tórax
Hallazgos: La aorta torácica es de calibre normal, no presenta calcificación significativa del segmento ascendente, hay mínima calcificación del arco y segmento descendente. Calcificación leve del plano valvular aórtico. Válvula protésica en posición mitral. Corazón aumentado de tamaño con gran crecimiento de la aurícula izquierda. No observo adenopatías mediastínicas. Tráquea y bronquios principales permeables. Pulmones adecuadamente insuflados, con finas opacidades atelectásicas en las bases pulmonares, sutura de alambre del esternón, no se demuestra contacto directo de estructuras vasculares mayores con la pared posterior del esternón.
Impresión: Control de estenosis aórtica, y valvulopatía mitral, gran crecimiento del aurícula a izquierda. No se observa calcificación significativa de la aorta ascendente.